INFORME DE TC DE TÓRAX
DESCRIPCIÓN DE HALLAZGOS: Tráquea y bronquios principales permeables y de calibre conservado. Gruesa banda lineal de aspecto cicatricial en el lóbulo superior izquierdo asociado a calcificaciones y disminución de volumen pulmonar a este nivel. También se observan bandas de aspecto cicatricial en ambos lóbulos inferiores y en el lóbulo medio. Pequeña opacidad nodular en el segmento posterior del lóbulo inferior derecho en vidrio esmerilado de 7 mm. Superficies pleurales normales. Grandes vasos de configuración y calibre conservdo. Corazón de tamaño normal. No se observan linfonodos hiliares o mediastínicos aumentados de tamaño.
IMPRESIÓN: Metástasis pulmonares operadas. Cambios postquirúrgicos. Pequeña opacidad nodular en el segmento posterior del lóbulo inferior derecho de naturaleza indeterminada.